Tomografía computada de tórax

Hallazgos:
Con respecto a examen previo persiste imagen de engrosamiento de la pared de la aorta, asimétrico, que se inicia a nivel del istmo y alcanza hasta el nivel del origen de las arterias renales, espontáneamente hiperdenso, respecto al estudio previo esta área de engrosamiento correspondiente a un hematoma intramural ha disminuido su espesor, de modo que ha aumentado el calibre del lumen permeable, y hay una discreta dilatación del calibre total de la aorta, el cual alcanza 3.6 cm. a nivel de la vena pulmonar superior (era de 3.4 cm. a este mismo nivel en el estudio previo). No se observa dilataciones focales. Respecto al estudio previo ya no son visibles los dos puntos de flujo al interior del hematoma. No se observa transformación a disección clásica ni signos de úlcera penetrante en este estudio, tampoco se demuestra dilataciones focales. La arteria pulmonar y sus ramas son permeables. Ha aparecido un derrame pleural izquierdo de leve cuantía, no hiperdenso. Persiste imagen colelitiasis y cálculo coraliforme del riñón derecho. No se demuestra imagen de infarto visceral.

Impresión:
Control de hematoma intramural tipo B, ya no se evidencia flujo al interior del hematoma. Respecto al estudio previo hay una leve dilatación aórtica. Ha aparecido mínimo derrame pleural izquierdo. Colelitiasis y cálculo coraliforme renal derecho.